Hallazgos:
Árbol traqueo bronquial principal permeable. Pulmones sin imágenes de condensación. Nódulos poligonales cisurales derechos de 4 mm (imagen 156) y otro de 6 mm (imagen 168), con aspecto de linfonodos pulmonares. Superficies pleurales y pericardio sin alteraciones. Corazón de tamaño normal. Grandes vasos mediastínicos de calibre y trayecto conservados. No se observan linfonodos mediastínicos aumentados de tamaño. Esqueleto torácico sin lesiones traumáticas ni infiltrativas.

Impresión:
Nódulos cisurales derechos con aspecto de linfonodos pulmonares.